TC de tórax
Hallazgos: Árbol tráqueo bronquial principal permeable, con traque en vaina de sable. Engrosamiento de la pared bronquiales bilaterales, mayor en los lóbulos inferiores, con algunas impactaciones mucosas. Enfisema centrolobulillar y paraseptal sin cambios significativos. Persisten los nódulos pulmonares descritos en los exámenes previos, sin cambios en número ni tamaño. Granuloma calcificado en segmento basal lateral del lóbulo inferior derecho, sin cambios. Atelectasias subsegmentarias bibasales y lingular. Superficies pleurales y pericardio sin alteraciones. Corazón de tamaño normal. Aorta ascendente levemente aumentada de calibre, mide hasta 41 mm sin cambios. Aorta descendente de calibre normal. Tronco de la arteria pulmonar dilatado, mide hasta 32 mm, sin cambios. Placas de ateroma calcificadas aórticas y en arterias coronarias. No se identifican linfonodos mediastínicos aumentados de tamaño. Esqueleto torácico sin lesiones infiltrativas. Quiste renal izquierdo sin cambios.
Impresión diagnóstica: Signos inflamatorios bronquiales mayor en los lóbulos inferiores. Enfisema pulmonar. Nódulos pulmonares en control, sin cambios respecto a estudio previo. Leve dilatación de las arteria pulmonar y aorta descendente, sin cambios. Arterioesclerosis aórtica y coronaria.